Tomografía computada de tórax

Hallazgos:
Examen técnicamente adecuado, con buena opacificación de la arteria pulmonar y sus ramas. No se observan defectos de llene en el árbol arterial pulmonar compatibles con trombos. Tronco de la arteria pulmonar de 23 mm de diámetro. Cámaras cardiacas de tamaño conservado, con relación VD/VI < 1. Grandes vasos mediastínicos sin alteraciones. No se observan linfonodos mediastínicos aumentados de tamaño. Mínimo derrame pleural derecho. No se identifica derrame pleural a izquierda ni derrame pericárdico. Árbol traqueo-bronquial principal permeable. Pulmones sin imágenes de condensación ni nódulos. Fina banda atelectásica basal derecha. Esqueleto torácico sin lesiones traumáticas ni infiltrativas evidentes.

Impresión:
Examen sin evidencias de tromboembolismo pulmonar. Mínimo derrame pleural derecho.